Tomografía computada de tórax

Hallazgos:
Arbol tráqueo bronquial principal permeable. Grandes vasos mediastínicos de trayecto y calibre normal. Ateromatosis cálcica de aorta y arterias coronarias. Pulmones poco insuflados con signos de fibrosis caracterizados por reticulillo intralobulillar, bronquiectasias y bronquiolectasias por tracción , panalización, de predominio en los segmentos basales y posteriores. No se observa derrame pleural ni neumotórax. Corazón de tamaño normal. No se observa derrame pericárdico. En los cortes abdominales se observa colelitiasis y un nódulo suprarrenal izquierdo de características indeterminadas.

Impresión:
Enfermedad pulmonar difusa con signos de fibrosis con patrón UIP. Colelitiasis. Nódulo suprarrenal izquierdo de características indeterminadas.